TC DE TÓRAX
HALLAZGOS: Tráquea y bronquios principales permeables. En el parénquima se observa un patrón de aspecto reticular grueso de predominio periférico, caracterizado por la presencia de líneas irregulares, bronquiectasias por tracción y escasa panalización. Estas alteraciones predominan en el pulmón izquierdo y comprometen también las regiones centrales. No se observan focos de condensación o nódulos. Calcificación pleural derecha. En el mediastino los grandes vasos tienen configuración y calibre conservado. El corazón es prominente en sus cavidades izquierdas. Hernia hiatal por deslizamiento. No se observan linfonodos hiliares o mediastínicos aumentados de tamaño. Nódulo tiroideo derecho que se extiende hacia el tórax, con un diámetro de 2,6 cm.
IMPRESIÓN: Hallazgos compatibles con enfermedad pulmonar intersticial difusa. Sus características no son características de UIP. En el diagnóstico diferencial considerar neumonitis por hipersensibilidad crónica. Ateromatosis aórtica.